Tomografía computada de tórax
Hallazgos: Examen técnicamente adecuado, con buena opacificación de la arteria pulmonar y sus ramas. No se observan defectos de llene en el árbol arterial pulmonar compatibles con trombos. Tronco de la arteria pulmonar de 28 mm de diámetro. Relación VD/VI < 1. Ambos valores en rango normal. Grandes vasos mediastínicos sin alteraciones. Árbol traqueo-bronquial principal permeable. Pulmones sin imágenes de condensación ni nódulos. Persiste banda atelectásica basal izquierda. Corazón de tamaño normal. Superficies pleurales y pericardio sin alteraciones. Reservorio de quimioterapia en pared torácica superior izquierda, con catéter subclavio izquierdo bien posicionado. Dilatación con nivel hidroaéreo y con retención de contenido a nivel del esófago cervical y porción proximal del esófago torácico, con zona de cambio de calibre y leve engrosamiento parietal a nivel de la anastomosis esófago-gástrica, sin cambios significativos respecto a examen previo. Se observan adenopatías mediastínicas de hasta 16mm, sin cambios significativos respecto a examen previo. Remanente tímico aumentado de tamaño, similar a examen previo. Glándula tiroides de aspecto nodular, con calcificación en el lóbulo derecho, sin cambios en relación a examen previo. Esqueleto torácico sin alteraciones significativas.
Impresión: Examen negativo para TEP Resto del examen sin cambios en comparación a control previo.